Hallazgos:
Se logra adecuado contraste a nivel de arteria pulmonar y ramas segmentarias, no se logra evidenciar extravasación del medio de contraste en las fases estudiadas. No se observan defectos de llene sugerentes de trombos. Arteria pulmonar a nivel de la bifurcación de calibre normal, mide 24 mm. Cámaras cardiacas de tamaño normal, sin desviación de septo y con relación VD/VI menor a 1. Mínimo derrame pericárdico. Grandes vasos mediastínicos de trayecto y calibre normal. Disminución del volumen pulmonar derecho. Persiste la condensación del LSD sin cambios respecto a estudio previo. Áreas de enfisema centrolobulillar y paraseptal bilaterales sin variaciones. Han aparecido múltiples áreas de atenuación en vidrio esmerilado de predominio en lingula y ambos segmentos basales de distribución centrolobulillar preferente en el lado izquierdo. Nódulo en segmento apico-posterior del lóbulo superior izquierdo de 21 mm sin variaciones. No se observa derrame pleural. Adenopatía para traqueal derecha de 14 mm. No se observa linfonodos mediastínicos aumentados de tamaño.

Impresión:
Examen negativo para tromboembolismo pulmonar. No se observan signos de sangrado activo. Las áreas en vidrio esmerilado descritas pueden corresponder a áreas de hemorragia alveolar o focos de infección. Resto del examen sin cambios significaivos.